Informe de TC de tórax

Descripción de hallazgos:
Se obtiene contraste adecuado de la arteria pulmonar y sus ramas hasta el nivel segmentario. No se observa defectos de llene sugerentes de trombos. Derrame pleural laminar a izquierda. Finas bandas atelectásicas en las bases pulmonares. Cámaras cardíacas aumentadas de tamaño. Electrodo marcapaso en ventrículo derecho. Se observa escasa cantidad de gas en aurícula derecha y un defecto de llene periférico ovalado compatible con trombo. Calcificaciones parietales aórticas.